Informe de TC de tórax

Descripción de hallazgos:
Árbol tráqueo-bronquial principal permeable. En la región central del lóbulo inferior derecho se observa una condensación mal definida, con un área hipodensa sólida en su espesor, de límites mal definidos, de 6 cm aproximadamente en su mayor dimensión en el plano axial, y que se extiende al mediastino adyacente contactando la VCS y el esófago, sin un claro plano de clivaje. Además, se asocia a engrosamiento parietal y compromiso de los bronquios subsegmentarios adyacentes. Ha desaparecido la opacidad de relleno alveolar del lóbulo medio, persistiendo algunas atelectasias subsegmentarias. Menor tamaño de la atelectasia parcial del lóbulo inferior derecho. Bandas atelectásicas en el lóbulo inferior izquierdo y língula. Derrame pleural laminar derecho. Adenopatías hiliar derecha de 12 mm y subcarinal de 11 mm en el eje menor. Algunos linfonodos mediastínicos calcificados. Resto del examen sin cambios significativo que consignar.

Impresión:
Lesión hipodensa del LID con extensión mediastínica, de aspecto neoplásico. Adenopatías subcarinal e hiliar derecha.